Informe de TC de tórax
Hallazgos: Prótesis de la aorta torácica desde arco aórtico medio hasta el tercio medio de aorta torácica descendente, con elementos metálicos indemnes. Persiste la falta de fijación distal en su aspecto anterior sin cambios. Arteria subclavia izquierda ocluida en el origen, con puente carotídeo - subclavio izquierdo permeable. Persiste la disección residual distal a la prótesis, sin cambios de tamaño respecto al estudio previo, tiene una extensión de 13 mm en el eje cefalocaudal y diámetro máximo de 37 mm, el del lumen verdadero mide 21 mm y el del lumen falso mide 16 mm. El resto de los grandes vasos mediastínicos son de trayecto y calibre normales. Adecuada opacificación de la arteria pulmonar y sus ramas. No se observan defectos de llene en el árbol arterial pulmonar. Tronco de la arteria pulmonar de 28 mm de diámetro. Corazón de tamaño normal. No observo derrame pleural ni pericárdico. Fractura antigua del cuerpo vertebral de T12, sin cambios respecto a estudio previo. Hernia hiatal por deslizamiento. Vía aérea principal permeable, con secreciones en el bronquio intermedio. Leve enfisema pulmonar paraseptal. En relación a foco de vidrio esmerilado peribroncovascular del segmento basal posterior del lóbulo inferior izquierdo actualmente se observa una condensación mal definida que determina retracción del parénquima adyacente.
Impresión diagnóstica: Endoprótesis de la aorta torácica con falta de fijación distal, sin cambios respecto a estudio previo. Disección residual de la aorta torácica descendente distal a la prótesis, sin cambios. Foco de relleno alveolar basal posterior izquierdo, pudiera ser residual. Indispensable controlar. Enfisema pulmonar. Hernia hiatal.